Hallazgos:
Disminución de volumen del segmento apical del lóbulo superior derecho donde se observa agrupamiento de estructuras bronquiales dilatadas y un pequeño nódulo calcificado. No observo nódulos pulmonares no calcificados. Fina imagen lineal de aspecto residual en el segmento lingular inferior. El árbol traqueo bronquial principal se observa permeable. Las estructuras vasculares mediastínicas no presentan alteraciones. No se observa linfonodos mediastínicos aumentados de tamaño. Cámaras cardiacas de tamaño normal.

Impresión:
Examen sin evidencias de extensión intra torácica de su enfermedad de base.